TC de tórax
Descripción de hallazgos: Examen limitado por artefacto de movimiento y respiración de la paciente. Se logra adecuado contraste a nivel de arteria pulmonar y sus ramas segmentarias. No se identifican defectos de llene endoluminales compatibles con trombos. Arteria pulmonar de calibre normal, mide hasta 30 mm de diámetro maximo. La relación ventrículo derecho - ventrículo izquierdo es menor a 1 y no se observa desviación del tabique interventricular hacia la izquierda. Aorta torácica, troncos arteriales supraaórticos y arteria pulmonar de calibre normales y permeables. Se identifica una arteria subclavia aberrante y cisura de la vena ácigos como variantes anatómicas Corazón de tamaño normal, sin derrame pericardico. Árbol tráqueo-bronquial principal de calibre normal y permeable. Pulmones regularmente insuflados, sin condensación ni nódulos. Mínimo derrame pleural, asociado a pequeñas atelectasias basales. No se observa neumotórax. No se observa linfonodos mediastínicos mayores a 10 mm.
Impresión: Examen negativo para tromboembolismo pulmonar actual. Mínimo derrame pleural, asociado a pequeñas atelectasias basales.